Informe de TC de tórax
Hallazgos: Árbol traqueo-bronquial principal permeable. Disminución del leve derrame pleural derecho tabicado con espesor máximo de 10mm y algunas burbujas de gas. Los lóculos visibles en estudio previo ya no son evidentes. Persisten las bandas parenquimatosas atelectásicas y residuales derechas de predominio en el lóbulo inferior, con mayor disminución del volumen pulmonar. Leve ascenso del hemidiafragma derecho. También se observan algunas bandas atelectásicas basales izquierdas. La condensación ha disminuido significativamente de tamaño. Tronco de arteria pulmonar y aorta de calibre normal. Escasa calcificación parietal en el arco aórtico y origen de la subclavia izquierda. Corazón de tamaño normal. Adenopatías subcarinales e hiliares derechas, estás últimas de hasta 18mm, que han aumentado de tamaño. Adenopatías axilares derecha de hasta 13 mm en su eje menor, similares. Alteración de la densidad ósea, caracterizada por aumento difuso de su densidad.
Impresión diagnóstica: Disminución del leve derrame pleural derecho tabicado, habiéndose resuelto los lóculos de mayor tamaño. Foco de condensación descrito en lóbulo medio, de menor tamaño. Persisten las bandas atelectásicas del pulmón izquierdo. Persistencia de las adenopatías subcarinales e hiliares y axilares derechas. Mínima ateromatosis aórtica. Alteración de la densidad ósea, que puede estar en contexto de enfermedad renal crónica